Hallazgos:
Vía aérea principal permeable. Engrosamiento del intersticio axial y periférico liso bilateral, mayor hacia las bases, asociado a algunas opacidades en vidrio esmerilado en el pulmón derecho. No se observa focos de condensación ni nódulos de carácter sospechoso. Derrame pleural moderado a extenso derecho, no loculado y con densidad de agua y leve a moderado derrame pleural izquierdo, con componente intracisural. No se observa neumotórax. Grandes vasos mediastínicos permeables y de calibre normal. Corazón aumentado de tamaño, a expensas de las cámaras izquierdas. No se observa derrame pericárdico. Calcificaciones coronarias. No se observa adenopatías. Marcapasos en región pectoral izquierda, con extremos de electrodos en orejuela derecha, tercio apical del VD y pared lateral del VI a través del seno coronario; el elemento de fijación activa del VD insinuado en el tejido adiposo epicárdico en 3,5 mm. Mínimo enfisema de partes blandas pectoral izquierdo. Sin lesiones óseas de aspecto agresivo. Cálculos calcificados en el lumen vesicular.

Impresión diagnóstica:
Derrame pleural bilateral mayor a derecha, según lo descrito. Signos de congestión pulmonar. Dilatación de cámaras cardíacas izquierdas. Ateromatosis coronaria. Colelitiasis.